TC de tórax
Hallazgos: Árbol traqueo-bronquial principal permeable. Pequeños nódulos pulmonares de hasta 4 mm, sin cambios. Persiste discreto engrosamiento lineal en la porción lateral de la cisura menor derecha y superficie pleural, marginada por tenue área en vidrio esmerilado, sin variaciones significativas. Resto de superficies pleurales y pericardio sin alteraciones. Grandes vasos en mediastino de calibre y trayecto conservado. Corazón de tamaño normal. Linfonodos mediastínicos e hiliares de tamaño normal. Esqueleto torácico sin lesiones de aspecto infiltrativo ni destructivo evidentes. Cambios degenerativos de columna dorsal.
Impresión: Pequeños nódulos pulmonares sin variaciones.